TC de tórax

Descripción de hallazgos:
Árbol traqueo-bronquial principal permeable. Sonda enteral con extremo distal en el cuerpo gástrico. Leve ascenso del hemidiafragma derecho. Pulmones sin nódulos sospechosos. Pequeñas áreas de vidrio esmerilado en los segmentos apical y anterior del lóbulo superior derecho y segmento anterior del LSI, adyacente a la pleura mediastínica. Atelectasia parcial de los lóbulos inferiores y atelectasia subsegmentaria lingular. Leve derrame pleural bilateral. Corazón de tamaño normal. Principales vasos mediastínicos de trayecto y calibre normales. Ateromatosis cálcica de la aorta y arterias coronarias. Catéter yugular derecho con extremo distal insinuado en la vena cava superior. No se observa adenopatías mediastínicas. Linfonodo de 6 mm paracardíaco derecho. No se observa lesiones óseas traumáticas destructivas en el esqueleto visualizado. Neumoperitoneo.

Impresión:
Pequeños focos de vidrio esmerilado en lóbulos superiores, inespecíficos, pudieran ser de origen inflamatorio. Derrame pleural bilateral leve. Ateromatosis aórtica y de arterias coronarias. Neumoperitoneo.